Descripción de hallazgos: Árbol traqueo-bronquial principal permeable. Bronquiectasia y bronquiolectasias por tracción. No hay imágenes de condensación. Engrosamiento pleuropulmonar apical bilateral de aspecto cicatricial, asociado a numerosos quistes pulmonares subpleurales de hasta 30 mm. Extensas opacidades reticulares subpleurales bilaterales, de predominio en segmentos basales y posteriores con panalización y bronquiectasias por tracción bilaterales. Superficie pericárdica sin alteraciones. Corazón de tamaño normal. Grandes vasos mediastínicos de trayecto normal. Leve dilatación del tronco de la arteria pulmonar de hasta 30 mm. Placas parcialmente calcificadas en aorta y troncos supraaórticos. Calcificaciones valvulares aórticas. No se observa linfonodos mediastínicos aumentados de tamaño. Esqueleto torácico sin lesiones.
Impresión: Enfermedad pulmonar intersticial con extensa fibrosis, asociado a colagenopatía. Leve dilatación del tronco de la arteria pulmonar. Ateromatosis aórtica y de troncos supraaórticos.